TC de tórax
Hallazgos: Vía aérea principal permeable. Persiste leve dilatación bronquial bilateral difusa. Contenido endoluminal que compromete casi por completo el lumen del bronquio lobar inferior izquierdo. Disminución de volumen global de ambos campos pulmonares. Progresión del componente condensante, con aumento de extensión de los focos de condensación en lóbulos inferiores y aparición de extenso foco en segmentos apical y posterior del LSD y, en menor medida, apicoposterior del LSI. Ha disminuido la extensión del componente en vidrio esmerilado. Se han resuelto en gran medida los focos de condensación en las regiones anteriores, en relación a cambio de posición. Ha aparecido leve derrame pleural bilateral. Corazón de tamaño normal. Calcificaciones coronarias. No se observa derrame pericárdico. Grandes vasos mediastínicos de calibre conservado. Calcificaciones parietales aórticas. Catéter yugular derecho con extremo distal en vena cava superior. No se han agregado adenopatías mediastínicas. Sonda enteral con extremo distal en fondo gástrico. No se observan lesiones óseas de carácter agresivo.
Impresión diagnóstica: Progresión del componente condensante parenquimatoso pulmonar, que dada la presencia de contenido endoluminal en bronquio lobar inferior izquierdo y al predominio en los segmentos declives, impresiona ser en parte secundario a aspiración. Ha aparecido derrame pleural bilateral leve. Resto sin cambios.